TOMOGRAFÍA COMPUTADA DE TÓRAX

HALLAZGOS:
Árbol traqueo bronquial principal permeable. Los numerosos nódulos pulmonares, la mayoría de ellos en vidrio esmerilado, no presentan variaciones. El mayor de ellos se ubica en el segmento anterior del LSD y mide 15 mm. El nódulo cavitado del segmento basal anteromedial del LII, de 6 mm, tampoco presenta variaciones. No se observa derrame pleural. Linfonodos mediastínicos sin cambios Aorta y arteria pulmonar de calibre normal. Corazón de tamaño normal. Nódulos mamarios con discreta disminución de tamaño. Aumento de tamaño de la glándula tiroides, con varios nódulos hipodensos, sin variaciones respecto a examen previo.

IMPRESIÓN:
Nódulos pulmonares en vidrio esmerilado estables en tamaño. Nódulos mamarios discretamente disminuídos de tamaño respecto a examen previo. Bocio multinodular